Informe de TC de tórax
Descripción de hallazgos: Gran lesión tumoral vascularizada en la mama izquierda, comprometiendo los cuadrantes externos, se asocia a engrosamiento difuso de la piel, y presencia de adenopatías en la axila izquierda, que miden hasta 20 mm. No hay adenopatías mediastínicas hiliares ni supraclaviculares. Vía aérea central permeable. Pulmones de volumen normal, bronquiectasia cilíndrica en segmento anterior del lóbulo superior derecho asociado a contenido bronquial denso, de aspecto secuelar. Escaso enfisema pulmonar. No se demostró nódulos pulmonares sospechosos ni tampoco masas pulmonares. No hay derrame pleural ni derrame pericárdico. No se demostró lesiones óseas. Corazón y vasos del mediastino de calibre normal. Calcificaciones en la pared de la aorta a nivel del arco y segmento descendente.
Impresión diagnóstica: Gran lesión tumoral de la mama izquierda con compromiso de la piel y adenopatías axilares ipsilaterales. No se demostró diseminación torácica. Ateroma de la aorta torácica.